TC de tórax
Descripción de hallazgos: Artefacto de movimiento respiratorio. Árbol tráqueo-bronquial principal permeable. Pulmones adecuadamente insuflados, sin imágenes de condensación. Múltiples nódulos pulmonares bilaterales de distribución aleatoria. Se identifica un nódulo de 6 mm en el segmento basal lateral del LID, el cual medía 4 mm en la tomografía previa (imagen 212). El resto de los nódulos pulmonares presentan estabilidad en el tamaño. No han aparecido nuevos nódulos pulmonares. Superficies pleurales y pericardio sin alteraciones. Corazón de tamaño normal. Grandes vasos mediastínicos de calibre y trayecto conservados. Tronco de la arteria pulmonar de 25 mm de diámetro. No se observa linfonodos mediastínicos de tamaño aumentado. Esqueleto torácico sin lesiones destructivas.
Impresión diagnóstica: Leve aumento de tamaño de un nódulo pulmonar del LID. Estabilidad en número y tamaño del resto de los nódulos pulmonares.